Hallazgos:
Árbol traqueo-bronquial principal permeable. Nódulo de 6 mm en el lóbulo medio paracisural y otros dos nódulos de hasta 5 mm en la língula. No se observan imágenes de condensación. Superficies pleurales y pericardio sin alteraciones. Corazón levemente aumentado de tamaño. Tronco de la arteria pulmonar aumentado de calibre, mide 32 mm. No se observan linfonodos mediastínicos aumentados de tamaño. Esqueleto torácico sin lesiones.

Impresión diagnóstica:
Pequeños nódulos pulmonares bilaterales, de carácter inespecífico. Aumento de calibre del tronco de la arteria pulmonar.